Descripción de hallazgos: Árbol traquebronquial principal permeable. Persiste nódulo sólido de 2 mm en el segmento superior del LID, sin cambios (imagen 73). Nódulo de 5 mm de atenuación en vidrio esmerilado en el segmento medial del LM (imagen 102), sin cambios. No se observa aparición de nuevos nódulos. Superficies pleurales y pericardio sin alteraciones. Corazón de tamaño normal. Grandes vasos mediastínicos de calibre y trayecto normales, permeables. Pequeño vaso mediastínico subaórtico de 2 mm sin cambios, que pudiera corresponder a ductus arerioso permeable. No se observan linfonodos mediastínicos aumentados de tamaño. Reservorio de quimioterapia en pared toráxica izquierda, con extremo distal en vena cava superior. Esqueleto toráxico sin evidencia de lesiones traumáticas ni destructivas.
Impresión diagnóstica: Estudio sin evidencia de diseminación toráxica de primario conocido. Resto del examen sin cambios con respecto a previo.